Tomografía computada de tórax

Hallazgos:
Vía aérea principal permeable, con secreciones no obstructivas en el lumen de la tráquea. Atelectasia parcial de los lóbulos inferiores. Leve enfisema pulmonar paraseptal y mínimo centrolobulillar. Opacidades parcheadas en vidrio esmerilado peribroncovasculares y periféricas en los lóbulos superiores y lóbulo medio. No se observa focos de condensación. Leve derrame pleural bilateral. Grandes vasos mediastínicos permeables y de calibre normal, placas de ateroma parietales aórticas calcificadas y no calcificadas, algunas de superficie irregular de la aorta descendente. Corazón con dilatación de las aurículas, leve derrame pericárdico. Dilatación de la vena cava inferior. No se observaron adenopatías intratorácicas. Sonda enteral avanzada a abdomen. Catéter central periférico izquierdo con extremo distal en aurícula derecha. Lesión osteolítica de márgenes escleróticos en el pedículo izquierdo de L1 y foco esclerótico en el cuerpo vertebral T3, inespecíficos. Pequeñas imágenes quísticas renales bilaterales.

Impresión diagnóstica:
Focos de vidrio esmerilado bilaterales, de aspecto inflamatorio. Leve derrame pleural bilateral. Dilatación biauricular. Leve derrame pericárdico. Ateromatosis aórtica. Enfisema pulmonar.